Informe de TC de tórax
Descripción de hallazgos: Examen con artefacto por movimiento. Dispositivo marcapasos en zona pectoral derecha con su electrodo distal ubicado en ventrículo derecho. Árbol tráqueo-bronquial prinicpal permeable con algunas secreciones en pared traqueal, sin cambios respecto a examen previo. Engrosamiento de las paredes bronquiales. No se observa imagen de condensación ni nódulos sospechosos. Vidrio esmerilado de predominio en regiones centrales y en relación a derrame pleural. Bandas atelectásicas bibasales. Aumento del derrame pleural bilateral, de mayor cuantía a derecha. Persiste derrame pericárdico similar. Cardiomegalia con aumento de tamaño de aurículas descrito en examen previo. Aorta de calibre y trayecto sin alteraciones. Presenta calcificaciones parietales en ramas coronarias, arco aórtico y segmento descendente. Tronco de la arteria pulmonar de calibre mide 32 mm de diámetro. No se observan linfonodos mediastínicos aumentados de tamaño. Esqueleto torácico sin lesiones destructivas.
Impresión: Sin imágenes de condensación. Derrame pleural bilateral moderado, mayor que en estudio previo. Cardiomegalia. Derrame pericárdico Vidrio esmerilado bilateral que puede estar en contexto de edema pulmonar. Ateromatosis coronaria y aórtica